DESCRIPCIÓN DE HALLAZGOS: Árbol traqueo-bronquial principal permeable. No se identifica focos de condensación, derrame pleural ni neumotórax. Pequeño nódulo de 3 mm en el segmento anterior del lóbulo superior izquierdo (imagen 104). Nódulo calcificado en el lóbulo medio, benigno. La vena subclavia derecha es de menor calibre en su tercio medio y elmedio de contraste pasa a través de colaterales de la pared torácica, ¿trombosis crónica?. Restantes vasos mediastínicos de trayecto y calibre normales, algunas placas ateromatosas aórticas y troncos supraaórticos. Calcificaciones coronarias. Corazón de tamaño normal, desviación aneurismática del septo interauricular hacia la derecha en aproximadamente 25 mm. No se identifica derrame pericárdico. No se identifica linfonodos mediastínicos aumentado de tamaño. Esqueleto torácico sin lesiones traumáticas ni destructivas.
IMPRESIÓN: Pequeño nódulo pulmonar del lóbulo superior izquierdo, de naturaleza indeterminada. Ateromatosis parcialmente calcificada aórtica, coronaria y troncos supraaórticos. Aneurisma del septo interauricular. Posible trombosis venosa crónica subclavia derecha.